Informe de TC de tórax
Descripción de hallazgos: Tráquea y bronquios principales permeables. Secreciones en la tráquea. Pérdida definición del lumen de bronquios para el segmento medial y lateral del lóbulo medio, posiblemente por secreciones. Leve a moderado enfisema paraseptal y centrolobulillar. No se observan focos de condensación. Bandas parenquimatosas cicatriciales en la base del hemitórax derecho. Leve atelectasia subpleural en el segmento basal posterior del lóbulo superior y segmento lateral del lóbulo medio. Engrosamiento pleural derecho de aspecto secuelar. Leve derrame pleural izquierdo. No se observan nódulos sospechosos. El tronco de la arteria pulmonar mide 30 mm. Corazón aumentado de tamaño, no se observa derrame pericárdico. Calcificaciones parietales aorticas y de tronco supra aórticos. No se observa linfonodos aumentados de tamaño. No se observa lesiones óseas traumáticas ni destructivas. Espondilosis dorsal. Quiste renal izquierdo. Nódulo tiroideo izquierdo de 11 mm.
Impresión diagnóstica: Enfisema pulmonar. Cambios cicatriciales basales derechos. Leve derrame pleural izquierdo. Ateromatosis aorto coronaria.